Tomografía computada de tórax
Hallazgos: Cánula de traqueostomía en posición adecuada. Se observan imágenes de relleno alveolar de distribución peribroncovascular en el lóbulo superior izquierdo y un foco de condensación de mayor tamaño en posición más central a nivel de la língula. Pequeño foco de condensación en los segmentos basales posteriores de ambos lóbulos inferiores. A izquierda se asocia a derrame pleural laminar. El árbol traqueobronquial principal se observa permeable. Línea venosa en vena cava superior. No se observa linfonodos mediastínicos aumentados de tamaño. Calcificaciones de los velos aórticos. Escasas imágenes de enfisema paraseptal y centrolobulillar.